Hallazgos: Pulmones poco insuflados. Árbol traqueo-bronquial principal permeable. Pulmones con opacidades en vidrio esmerilado difuso en ambos campos pulmonares y el que es de predominio bibasal. Sin imágenes de condensación ni nódulos mayor de 5 mm. No se identifica derrame pleurales. Pericardio sin alteraciones. Corazón aumentado de tamaño expensa de sus cavidades izquierdas. Grandes vasos mediastínicos de trayecto y calibre normales. Leve ateromatosis no calcificada de aorta y grandes vasos. Linfonodo o paratraqueal inferior derecho de 10 mm. Esqueleto torácico sin lesiones traumáticas ni infiltrativas evidentes. Hernia hiatal por deslizamiento.
Impresión: Vidrio esmerilado difuso de predominio bibasal que puede estar en contexto de hipoinsuflación o tener origen inflamatorio - infeccioso. Se sugiere controlar. Cardiomegalia. Adenopatía paratraqueal inferior derecha.